Informe de TC de tórax

Antecedentes clínicos:
Trombocitopenia. Linfopenia. Sepsis de foco pulmonar. Obs tromboembolismo pulmonar.

Descripción de hallazgos:
En el territorio vascular pulmonar no se observan defectos de llene que sugieran trombos. El tronco de la arteria pulmonar es de calibre normal, mide 27 mm. Corazón de tamaño normal. La relación VD - VI es menor de 1. Aorta torácica trayecto y calibre conservado. Extensa condensación que compromete el lóbulo inferior casi en su totalidad y parte del lóbulo superior izquierdo, este último de menor de densidad, sin evidentes áreas de necrosis. Derrame pleural bilateral leve, sin signos de tabicación. Atelectasia pasiva del lóbulo inferior derecho asociado al derrame. Algunas opacidades en vidrio esmerilado peribronquial en el lóbulo inferior derecho. No se observan adenopatías mediastínicas o hiliares Hernia hiatal por deslizamiento. Linfonodos cervicales inferiores axilares normales. Estructura ósea sin lesiones destructivas o infiltrativas.

Impresión:
Examen sin hallazgos sugerentes de tromboembolismo pulmonar. Extensa de condensación pulmonar izquierda compatible con neumonía. Derrame pleural bilateral leve. Hernia hiatal.